INFORME DE TC DE TÓRAX
HALLAZGOS: Adecuada opacificación de la arteria pulmonar y sus ramas. El tronco de la arteria pulmonar mide 2.7 cm de diámetro. No observo defectos de llene sugerentes de trombos. Relación VD/VI menor de 1. Leve cardiomegalia. Aorta ascendente con un diámetro de 3.6 cm A nivel del mediastino existe un ganglio calcificado en el espacio prevascular y uno subcarinal. Arbol tráqueo bronquial principal permeable. Como variante anatómica se observa un lóbulo ácigos a derecha. Hacia las bases pulmonares se observa engrosamiento de los septos interlobulillares, asociado a areas de aumento de la atenuación en vidrio esmerilado, engrosamiento del intersticio axial y peribroncovascular.
IMPRESIÓN: Examen negativo para tromboembolismo pulmonar. Leve cardiomegalia. Signos de edema intersticial.